Informe de TC de tórax

Descripción de hallazgos:
Tráquea y bronquios permeables. Dilatación bronquial cilíndrica en la regiones basales de ambos lóbulos inferiores, LM y língula. Focos de menor atenuación en el parénquima que sugiere cambios obstructivos de la vía aérea distal. No se observan focos de condensación ni nódulos sospechosos. Bandas atelectásicas subsegmentarias bilaterales. Superficies pleurales normales, sin derrame. Aorta torácica con placas de ateroma en el cayado y aorta descendente. Aumento calibre del tronco de la arteria pulmonar, mide 36 mm. Corazón de tamaño normal. Calcificaciones en el anillo de la válvula mitral. No se observan linfonodos hiliares o mediastínicos aumentados de tamaño. No se identifican lesiones óseas.

Impresión diagnóstica:
Bronquiectasias cilíndricas bilaterales. Cambios obstructivos de la vía aérea distal. Aumento de calibre del tronco lateral pulmonar sospechosos de hipertensión pulmonar. Aterosclerosis aórtica.